Tomografía computada de tórax
Hallazgos: Aorta permeable, con aumento difuso circunferencial del grosor parietal, con captación homogénea del medio de contraste y discreto aumento de densidad del tejido adiposo adyacente. Este compromiso se extiende a las arterias subclavias, alcanzando hasta las porciones visibles de las arterias axilares, sin determinar estenosis significativa del lumen. Arterias carótidas comunes permeables, simétricas, de calibre conservado, sin significativos cambios inflamatorios. No se identifica alteraciones en el origen de las arterias coronarias. El grosor parietal máximo es de 5 mm en la aorta descendente. No se identifica flap de disección, aneurismas o trombosis. El tronco arteria pulmonar es de calibre normal, así como sus ramas, permeables. El anillo valvular aórtico mide 20 x 23 mm, porción sinusal 28 x 29 mm, unión sino-tubular de 36 x 33 mm, aorta ascendente de 39 x 41 mm, arco aórtico transverso de 32 x 33 mm, itsmo 32 x 31 mm y aorta descendente de 33 x 33 mm. Ateromatosis calcificada aórtica. Corazón de tamaño normal. No se observa derrame pericárdico. Linfonodos mediastínicos de tamaño normal. Superficies pleurales y pericardio sin alteraciones. Tráquea y bronquios principales permeables. No se identifica imágenes de condensación ni nódulos sospechosos. Como variante se identifica lóbulo de la vena ácigos. Esqueleto torácico sin lesiones traumáticas o de aspecto agresivo.
Impresión diagnóstica: Arteritis de grandes vasos, con compromiso de aorta y arterias subclavias. Considerar arteritis de células gigantes. Leve dilatación de aorta ascendente. Ateromatosis aórtica.